Tomografía computada de tórax
Hallazgos: Árbol traqueo-bronquial principal permeable. Nódulos pulmonares sólidos bilaterales, el de mayor de ellos de 12 mm, en el segmento anterior del LSD, todos sin cambios significativos con respecto a estudio previo. No se identifica aparición de nuevos nódulos. Escaso enfisema centrolobulillar, sin cambios. No se observan imágenes de condensación. Superficies pleurales y pericardio sin alteraciones. Corazón de tamaño normal. Ateromatosis coronaria. Grandes vasos mediastínicos de trayecto y calibre normales. Calcificaciones parietales aórticas y en los planos valvulares mitral y aórtico. Adenopatías mediastínicas paratraqueal inferior izquierda y periesofágicas de hasta 10 mm, sin cambios. Tiroides difusamente aumentada de tamaño, con lesiones nodulares bilaterales, sin cambios. Adyacente al extremo proximal de la prótesis esofágica, se observa mayor engrosamiento parietal concéntrico esofágico, con lumen filiforme a este nivel y similar dilatación del esófago proximal con respecto a estudio previo. Esqueleto torácico sin lesiones infiltrativas evidentes.
Impresión: Mayor engrosamiento parietal esofágico supraprotésico. Control de nódulos pulmonares, estables en número y tamaño con respecto a estudio previo. INFORME PACIENTE PROTOCOLO SEGÚN RECIST V 1.1 LESIONES TARGET Nº Órgano Subsitio Medidas (mm) Previo (mm) 1 Pulmón LSI (Img 63 ) 4 4 2 Pulmón LSI (Img 76) 11 11 3 Mediastino Periesofágico (Img 124 ) 10 10 Sumatoria Total 25 25 LESIONES NO TARGET Nº Órgano Subsitio 1 Pulmón bilateral Presente Ä LESIONES NUEVAS Nº Órgano Subsitio Medidas (mm) 1 NO